Informe de TC de tórax

Hallazgos:
Árbol traqueo-bronquial principal permeable. Leve enfisema centrolobulillar. No se observan imágenes de condensación. Nódulos de 4, 7 y 10 mm en el segmento apical del lóbulo superior derecho y en lóbulo inferior respectivamente, de menor tamaño respecto a estudio previo (imágenes 94, 146 y197) Resto de los nódulos, sin cambios. No se observa derrame pleural ni pericárdico. Corazón de tamaño normal. Grandes vasos mediastínicos de trayecto y calibre normales. Ateromatosis aortica leve. No se observan linfonodos mediastínicos aumentados de tamaño. Secuelas de fracturas de cuarto y quinto arcos costales a derecha. Costilla cervical izquierda, como variante anatómica. Esqueleto torácico sin lesiones infiltrativas evidentes. Reservorio de quimioterapia en espesor de tejido subcutáneo sobre músculo pectoral mayor derecho, con extremo distal de catéter situado en vena cava superior.

Impresión:
Nódulos pulmonares de menor tamaño respecto a estudio previo. Enfisema pulmonar leve. Ateromatosis aórtico leve.